Tomografía computada de tórax

Descripción de hallazgos:
Tráquea y árbol bronquial principal permeables. No se observan focos de condensación ni nódulos sospechosos. Discreto retículo subpleural en zonas de declive y banda atelectásica de lóbulo inferior izquierdo. Superficie pleural sin alteraciones. Corazón de tamaño normal. Pericardio sin alteraciones. Calcificaciones en vasos coronarios. Grandes vasos mediastínicos de trayecto conservado. La arteria pulmonar mide 30mm. Mínima ateromatosis calcificada del arco aórtico. Catéter PICC line con extremo distal en vena cava superior. Linfonodo hiliar derecho prominente sin cambios significativos. Pequeñas adenopatías pericardio frénicas derechas, sin cambios. Espondilosis dorsal.

Impresión:
Leve dilatación del tronco de la arteria pulmonar, sin cambios. Ateromatosis aortocoronaria.